TC DE TÓRAX
HALLAZGOS: Vía aérea principal permeable. No se observa focos de condensación ni nódulos pulmonares sospechosos. Moderado enfisema pulmonar de predominio centrolobulillar. Opacidades en banda en el segmento apical de lóbulo superior derecho, asociadas a retracción del parénquima adyacente. No se observa derrame pleural. Grandes vasos mediastínicos permeables y de calibre conservado, con placas de ateroma calcificadas parietales aórticas y de troncos supraaórticos. Corazón de tamaño conservado. Calcificaciones coronarias. No se observa derrame pericárdico. Algunos linfonodos hiliares derechos calcificados. Linfonodos mediastínicos de hasta 10 mm a nivel paratraqueal inferior derecho. En la mama izquierda se observa un una masa mal delimitada sólida, con áreas hipodensas de aspecto necrótico, de límites mal definidos y que no alcanza a ser visualizada de forma completa en este estudio, se acompaña de algunas lesiones nodulares más pequeñas en el espesor de los músculos de la región pectoral ipsilateral que siguen el comportamiento de la masa principal con el medio de contraste, de hasta 21 mm, asociada a adenopatías axilares y retropectorales izquierdas de hasta 17 mm. Linfonodos en la cadena mamaria interna izquierda de hasta 5 mm en el eje menor. Esqueleto torácico sin lesiones infiltrativas. Quiste renal izquierdo de 48 mm.
IMPRESIÓN: Masa mamaria izquierda de aspecto neoplásico, asociada a nódulos satélite en el plano muscular pectoral ipsilateral y a adenopatías retropectorales, axilares y mamarias internas izquierdas. Enfisema pulmonar. Cambios de aspecto cicatricial en el lóbulo superior derecho. Ateromatosis aortocoronaria.